Tomografía computada de tórax

Hallazgos:
Árbol tráqueo-bronquial principal permeable. Pulmones bien insuflados, sin imágenes de condensación. Opacidad nodular de 5 mm en lóbulo medio. No se observa derrame pleural. Grandes vasos mediastínicos de trayecto y calibre normal. Ateromatosis cálcica aórtica principalmente distribuidas en el cayado y aorta descendente. Calcificaciones en troncos supraaórticos. No se observan linfonodos mediastínicos aumentados de tamaño. Corazón de tamaño normal. Calcificación de arterias coronarias. Hernia hiatal con parte del fondo gástrico en el tórax

Impresión:
Ateromatosis aórtica y coronaria. Hernia hiatal por deslizamiento.